Descripción de hallazgos:
Se obtuvo adecuada opacificación del tronco y las ramas de la arteria pulmonar. No se encontró defectos de llene sugerente de trombos. Hay moderado artefacto de movimiento respiratorio. Atelectasia de ambos lóbulos inferiores. Tráquea y bronquios principales permeables, no hay opacidades pulmonares que sugieran infarto pulmonar. Derrame pleural bilateral moderado. Aumento difuso de tamaño de la glándula tiroides. Esófago torácica de características normales. Corazón aumentado de tamaño. Fracturas costales consolidadas a izquierda. Marca paso en pared torácica superior izquierda con extremo distal en la región apical del ventrículo derecho. Pequeña hernia hiatal. Aorta torácica elongada tortuosa y con calcificación parietal.

Impresión:
Examen sin evidencias de tromboembolismo. Bocio difuso. Derrame pleural bilateral asociado a atelectasia de lóbulos inferiores. Pequeña hernia hiatal. Cardiomegalia.